TC DE TÓRAX
HALLAZGOS: Árbol traqueo-bronquial principal permeable. Pulmones adecuadamente insuflados, sin nódulos sospechosos evidentes. Opacidades en vidrio esmerilado bilaterales de predominio periférico, asociadas a engrosamiento septal con patrón en empedrado, y algunos focos de condensación y bandas parenquimatosas hacia las porciones en declive de ambos lóbulos inferiores. Superficies pleurales y pericardio sin alteraciones. Corazón de tamaño normal. Grandes vasos mediastínicos de trayecto y calibre normales. No se observan linfonodos mediastínicos ni axilares aumentados de tamaño. Esqueleto torácico sin lesiones infiltrativas ni traumáticas. Nódulo tiroideo hipodenso de 11 mm derecho.
IMPRESIÓN: Hallazgos tomográficos altamente sugerentes de neumonía por COVID-19. Nódulo tiroideo derecho.